Tomografía computada de tórax

Hallazgos:
Tráquea y bronquios permeables. Secreciones en el lumen traqueal. Tubo traqueal bien situado. En el parénquima se observan opacidades de relleno alveolar y en vidrio esmerilado en ambos pulmones que comprometen principalmente las regiones posteriores, y superiores del pulmón izquierdo. Disminución de volumen en los lóbulos inferiores. No se observa derrame pleural. Ascenso del hemidiafragma izquierdo. Grandes vasos de configuración y calibre normal. Ateromatosis aórtica. Corazón de tamaño normal. No se observa derrame pericárdico. Hernia hiatal.

Impresión diagnóstica:
Las opacidades pulmonares visibles pueden estar dadas por aspiración.